TOMOGRAFÍA COMPUTADA DE TÓRAX

HALLAZGOS:
Árbol tráqueo-bronquial principal permeable. Engrosamiento difuso del árbol bronquial. Pulmones sin imágenes de condensación. Algunas densidades reticulares subpleurales limitadas al aspecto posterior de ambos lóbulos inferiores y otra en el segmento anterior del lóbulo superior derecho, asociadas a tenue vidrio esmerilad, las cuales persisten en adquisición en prono. Trazas de enfisema centroacinar. Opacidad nodular alargada y mal definida de 11 mm, de densidad mixta con algunos focos puntiformes de mayor densidad, localizada en segmento basal posterior del lóbulo inferior derecho (imagen 197) de 11 mm. Nódulos calcificados de hasta 4 mm en el segmento posterior del lóbulo superior derecho y otro en relación a la cisura derecha. Bronquiectasia varicosa aislada en el segmento apical del lóbulo superior derecho. No se observa derrame pleural ni pericárdico significativo. Tronco de la arteria pulmonar y aorta de calibre normal. Leve dilatación de la rama derecha de la arteria pulmonar, que alcanza 26 mm. El tronco de la arteria pulmonar mide 22 mm Placas de ateroma calcificadas aortocoronarias y de vasos supraórticos. No se observa linfonodos mediastínicos aumentados de tamaño. Corazón de tamaño normal. Engrosamiento del tabique interauricular de densidad grasa, sugerentes de hiperplasia lipomatosa del septo interaurcular. Calcificaciones en plano valvular aórtico. Fracturas antiguas de los arcos posteriores de las 4°, 5°, 6° y 7° costillas derechas. En imágenes del abdomen se identifica ateromatosis en el origen de las ramas viscerales y divertículos no complicados del colon descendente.

IMPRESIÓN:
Enfisema pulmonar leve y signos incipientes de enfermedad intersticial de predominio en bases pulmonares y sin elementos de fibrosis. Pudieran estar en relación al hábito tabáquico. Opacidad nodular basal izquierda, indeterminada. Se sugiere control en 3 meses. Bronquiectasia aislada derecha. Ateromatosis aortocoronaria y de vasos supraórticos. Calcificaciones en el plano valvular aórtico. Fracturas costales antiguas derechas.